TC de tórax

Descripción de hallazgos:
Árbol tráqueo-bronquial principal permeable. Leve engrosamiento bronquial bilateral. Pulmones bien insuflados, no se observan nódulos mayores de 4mm. Opacidades reticulares y líneas irregulares en relación a los segmentos basales de ambos lóbulos inferiores de predominio derecho. No se visualiza panalización. En el lóbulo medio se observa engrosamiento bronquial y opacidades nodulares con morfología de árbol en brote. No se observa derrame pleural. No se observa linfonodos mediastínicos aumentados de tamaño. Grandes vasos mediastínicos de trayecto y calibre normal. Calcificaciones parietales aórticas y en arterias coronarias. Corazón de tamaño normal.

Impresión:
Leve patrón reticular basal bilateral que puede ser un hallazgo normal o manifestación una enfermedad intersticial inicial. Algunos signos inflamatorios bronquiales y de la vía aérea pequeña en el lóbulo medio.